TC DE TÓRAX
HALLAZGOS: Árbol traqueo-bronquial principal permeable. Pulmones adecuadamente insuflados, sin imágenes de condensación. Pequeña cisura accesoria en el segmento apicoposterior del lóbulo superior izquierdo. Nódulo de 3 mm adyacente a la cisura mayor izquierda y de morfología poligonal (imagen 204), que puede corresponder un linfonodo intrapulmonar. Finas bandas atelectásicas en el lóbulo medio y língula. No se observa derrame pleural. Corazón de tamaño normal. Pericardio sin alteraciones. Grandes vasos mediastínicos de trayecto y calibre normales. Como variante anatómica la arteria vertebral izquierda nace del arco aórtico. No se observa linfonodos mediastínicos ni hiliares aumentados de tamaño. Esqueleto torácico sin lesiones traumáticas ni destructivas evidentes.
IMPRESIÓN: Estudio torácico sin evidencia de diseminación de primario conocido.